Informe de TC de tórax

Descripción de hallazgos:
Árbol traqueo-bronquial principal permeable. Pulmones adecuadamente insuflados, sin imágenes de condensación. Nódulo pulmonar de 3 mm en el segmento basal anteromedial del lóbulo inferior izquierdo (imagen 244), sin cambios. No se observa derrame pleural. Corazón de tamaño normal. Pericardio sin alteraciones. Grandes vasos mediastínicos de trayecto y calibre normales. No se observa linfonodos mediastínicos aumentados de tamaño. Esqueleto torácico sin lesiones traumáticas ni destructivas. Hernias diafragmáticas posteriores con contenido adiposo, sin cambios.

Impresión:
Pequeño nódulo basal izquierdo, estable.